Descripción de hallazgos:
Bronquiectasias basales bilaterales cilíndricas y quísticas. Focos de condensación de distribución parcheda en ambos lóbulos superiores mayor a derecha. Moderado derrame pleural derecho sin evidente engrosamiento pleural en este examen sin uso de contraste. Grandes vasos de trayecto y calibre normal. Ateromatosis aórtica y de arterias coronarias. Moderado derrame pericárdico. Electrodos marcapasos en aurícula y ventrículo derecho. Linfonodos mediastínicos levemente aumentados de tamaño, de hasta 13 mm.

Impresión:
Foco de condensación en ambos lóbulos superiores. Bronquiectasias bilaterales. Moderado derrame pleural derecho. Moderado derrame pericárdico. Arteriosclerosis aórtica y arterias coronarias.